INFORME DE TC DE TÓRAX

HALLAZGOS:
Árbol traqueo bronquial principal permeable. Engrosamiento de paredes bronquiales y algunas bronquiectasias cilíndricas bilaterales. Bandas lineales que provocan retracción del parénquima del lóbulo superior izquierdo, de aspecto secuelar. No se observa imágenes de condensación. Extenso enfisema centrolobulillar y paraseptal. El pulmón izquierdo presenta menor densidad, con menor número de estructuras vasculares. Nódulo de 4 mm en segmento anterior de lóbulo superior derecho (imagen 86). Nódulos de 3 y 4 mm en segmento apicoposterior del lóbulo superior izquierdo (imagen 57, 64 y 83). Nódulo calcificado en el lóbulo inferior izquierdo, benigno. No se observa derrame pleural. Imagen lineal hiperdensa en la base pleural izquierda, inespecífica. Corazón de tamaño normal. Fina calcificación del anillo mitral. Grandes vasos mediastínicos de calibre normales. Ateromatosis cálcica aórtica y de vasos supraaórticos. No se observa linfonodos mediastínicos aumentados de tamaño. Linfonodos calcificados subcarinales e hiliar derecho. Esqueleto torácico sin lesiones traumáticas ni destructivas.

IMPRESIÓN DIAGNÓSTICA:
Nódulos pulmonares bilaterales de naturaleza indeterminada. Extenso enfisema pulmonar. Bronquiectasias bilaterales y algunos signos sugerentes de bronquiolitis constrictiva del pulmón izquierdo. Ateromatosis aórtica y de vasos supraaórticos.